Informe de TC de tórax
Descripción de hallazgos: Examen artefactuado por movimientos respiratorios del paciente. Arbol traqueo-bronquial principal permeable, discreta deformidad de la region glotica. No se identifican imágenes de condensación. Opacidades nodulares centrolobulillares agrupadas en un pequeño foco con imagen de árbol en brote en lóbulo medio, pequeño nódulo calcificado de 5 mm del segmento basal posterior del lóbulo inferior derecho. Escasas areas hipodensas de patron sugerente de bronquiolitis obliterativa en LID, y en menor medida LSD. Nódulos calcificados en lóbulo inferior derecho. No se identifica derrame pleural ni neumotórax. Linfonodos mediastínicos de tamaño normal. Algunos de éstos están calcificados particularmente subcarinales e hiliares derechos. Grandes vasos mediastínicos de trayecto y calibre normales. Se identifican algunas calcificaciones parietales de la aorta y de las arterias coronarias. Además, se identifican calcificaciones leves de la válvula aórtica. Corazón de tamaño normal. No se identifica derrame pericárdico. Imagen parcialmente calcificada nodular, que mide hasta 22 mm de diámetro en relación al domo hepático. Imagen esclerótica sugerente de fractura consolidada del 6° arco lateral derecho.
Impresión: Pequeño foco de bronquiolitis del lóbulo medio, de origen posiblemente infeccioso. Escasas areas de disminucion de la densidad del parenquima pulmonar de patron obliterativo. Ateromatosis coronaria.